TC de tórax

Descripción de hallazgos:
Vía aérea principal permeable. No se observa imágenes de condensación ni nódulos de carácter sospechoso. Finas bandas atelectásicas bibasales, mayores a izquierda. Superficies pleurales y pericardio sin alteraciones. Corazón de tamaño normal. Grandes vasos mediastínicos de trayecto y calibre normales. Placas parietales aórticas calcificadas. No se observan linfonodos mediastínicos aumentados de tamaño. Esqueleto torácico sin lesiones destructivas evidentes. Colelitiasis y pequeño cálculo renal izquierdo.

Impresión:
Ateromatosis aórtica. Resto del examen de tórax sin hallazgos patológicos.